TC DE TÓRAX
HALLAZGOS: Tronco y ramas intrapulmonares de la arteria pulmonar de calibre normal, sin evidencia de tromboembolismo Corazón de tamaño normal sin dilatación de VD. Tráquea y bronquios principales permeables, pulmones poco insuflados con atelectasia pasiva parcial de ambos lóbulos inferiores, asociada a moderado derrame a izquierda. Engrosamiento de septos interlobulillares e intersticio peribroncovascular compatible con edema intersticial. No observo adenopatías mediastínicas. Sonda por esófago torácico . Reservorio de quimioterapia superior derecho con extremo distal del catéter en vena cava inferior.
IMPRESIÓN DIAGNÓSTICA: Negativo para tromboembolismo pulmonar. Signos de edema pulmonar intersticial. Atelectasias bibasales. Derrame pleural izquierdo.